TC de tórax
Hallazgos: Árbol traqueo-bronquial principal permeable, con escasas secreciones móviles en la tráquea. Pulmones sin imágenes de condensación ni nódulos sospechosos. Leve enfisema paraseptal y bulas apicales, sin variaciones. Persiste leve derrame pleural bilateral, mayor izquierda, de similar cuantía. Corazón levemente aumentado de tamaño a expensas de cavidades izquierdas. Pericardio sin alteraciones. Leve aumento de grosor de las paredes del VI, alcanzando 12 mm. Trombosis de aspecto crónico yugular interna bilateral, braquiocefálica, subclavia derecha y parte de la vena cava superior, asociado a múltiples colaterales venosas hacia la pared torácica, sin cambios significativos. Dilatación del tronco de la arteria pulmonar con un calibre de hasta 31 mm. Placas de ateroma parcialmente calcificadas aórticas, algunas de superficie ulcerada en aorta descendente. No han aparecido linfonodos mediastínicos aumentados de tamaño. Alteración difusa de la densidad y de la estructura ósea, concordante con enfermedad renal crónica de base. Se ha instalado un catéter venoso en vena cava inferior, con extremo distal en la aurícula derecha.
Impresión: Leve derrame pleural bilateral, algo mayor a izquierda. Resto sin variaciones respecto a examen previo.